Informe de TC de tórax
Hallazgos: Vía aérea central principal permeable. Focos de condensación bilaterales y algunas opacidades en vidrio esmerilado en todos los lóbulos pulmonares de distribución predominante periférica. Los mayores focos de condensación se ubican en ambos lóbulos inferiores, donde se asocia a disminución del volumen pulmonar. Corazón de tamaño normal. Grandes vasos del mediastino de calibre y trayecto conservado. Tronco de la arteria pulmonar de 27 mm. Superficies pleurales y pericardio sin alteraciones. Linfonodos mediastínicos menores de 10 mm. Esqueleto torácico sin lesiones agresivas evidentes. Aumento difuso de la densidad hepática.
Impresión diagnóstica: Hallazgos altamente sugerentes de neumonía covid 19. Esteatosis hepática difusa.